Hallazgos:
Vía aérea traqueobronquial permeable. Traquea de configuración en vaina de sable. Leve enfisema paraseptal bilateral. No se observa imágenes de condensación ni nódulos. Leve derrame pleural bilateral, asociado a atelectasia parcial de ambos lóbulos inferiores, mayor a derecha. Corazón de tamaño normal. Pericardio sin alteraciones. Leve aumento de calibre del tronco de la arteria pulmonar, mide 31 mm. Placas de ateroma calcificadas en aorta, ramas supraaórticas y arteria descendente anterior. No se identifican linfonodos mediastinicos aumentados de tamaño. Esófago distendido con contenido hipodenso en su interior.

Impresión:
Leve enfisema pulmonar. Leve derrame pleural bilateral mayor a derecha, asociado a atelectasia pasiva parcial de ambos lóbulos inferiores. Dilatación leve del tronco de la arteria pulmonar.